Descripción de hallazgos:
Árbol traqueo bronquial principal permeable. Leve engrosamiento las paredes bronquiales. Tapones mucosos subsegmentarios. Foco de condensación periférico marginado por vidrio esmerilado y pequeños nódulos centrolobulillares en segmento lateral del lóbulo medio. Pequeños nódulos centrolobulillares en vidrio esmerilado periféricos en los restantes lóbulos pulmonares. Tenue vidrio esmerilado en el aspecto posterior del segmento superior del LID. Atelectasia parcial del LID. Nódulo calcificado de 7 mm (231) en segmento lingular inferior, benigno. No se observan nódulos sospechosos. Derrame pleural derecho leve. Corazón aumentado de tamaño, a expensas de cavidades izquierdas. Gruesas calcificaciones en válvula mitral y velos de válvula aórtica. Ateromatosis coronaria. Discreto derrame pericárdico. Grandes vasos mediastínicos de trayecto y calibre normal. Tronco de la arteria pulmonar mide 28 mm. Placas de ateromas calcificadas parietales aórticas y en porciones visibles de trocos supraaórticos. No se observan linfonodos hiliares ni mediastínicos aumentados de tamaño. Pequeño nódulo tiroideo hipodenso izquierdo de 5 mm. No hay evidencia de lesiones óseas de aspecto agresivo. Cambios degenerativos multisegmentarios de la columna cervicodorsal, con aumento de la cifosis dorsal.

Impresión:
Foco de condensación en lóbulo medio y signos de bronquiolitis infecciosa. Estos hallazgos son atípicos para neumonía por COVID-19. Considerar etiología bacteriana. Leve derrame pleural derecho. Atelectasia parcial del LID. Dilatación atrioventricular izquierda. Degeneración esclerótica valvular mitral y aórtica. Discreto derrame pericárdico. Ateromatosis aortocoronaria y supraaórtica. Pequeño nódulo tiroideo izquierdo.